TC de tórax

Descripción de hallazgos:
Aorta torácica de calibre y trayecto conservados en todos sus segmentos, no identificando imágenes sugerentes de disección. Presenta un calibre máximo de 35 mm a nivel de la aorta ascendente. Escasas placas ateromatosas hipodensas en aorta descendente. Tronco de la arteria pulmonar de 27 mm de diámetro. Corazón de tamaño normal. Escasas calcificaciones en el plano valvular aórtico. Linfonodos mediastínicos menores de 10 mm. Superficies pleurales y pericardio sin alteraciones. Árbol traqueo-bronquial principal permeable. Pulmones adecuadamente insuflados, sin imágenes de condensación ni nódulos sospechosos. Nódulo calcificado benigno de 3mm en el segmento basal posterior del LID (Imagen 169). Esqueleto torácico sin lesiones de aspecto infiltrativo ni destructiva evidentes. Bloque vertebral D3-D4, con fusión de elementos posteriores. Cambios degenerativos en columna dorsal media. En los segmentos visibles del abdomen se identifican divertículos de colon sin signos de complicación.

Impresión:
Leve ateromatosis aórtica.